Hallazgos: Árbol tráqueo-bronquial principal permeable. No se observa imágenes de condensación. Nódulos pulmonares de 3 y 4 mm en los segmentos superior del lóbulo inferior derecho y basal lateral del lóbulo inferior izquierdo, respectivamente, sin cambios. Pequeños nódulos en vidrio esmerilado de hasta 4 mm en el lóbulo inferior derecho y opacidad alargada en vidrio esmerilado en el segmento basal posterior del lóbulo inferior izquierdo, sin cambios. No se observa derrame pleural. Grandes vasos mediastínicos de trayecto normal. Escasa representación de la vena innominada. Placas de ateroma en troncos supraaórticos. Corazón de tamaño normal. No se observa linfonodos mediastínicos aumentados de tamaño. Aumento de tamaño de la glándula tiroides, con nódulos hipodensos bilaterales de hasta 14 mm. Reservorio en pared torácica anterior izquierda con catéter con extremo en vena cava superior.
Impresión: Nódulos pulmonares bilaterales de naturaleza indeterminada, sin cambios respecto a examen previo. Bocio multinodular. Posible trombosis crónica de vena innominada. Ateromatosis de troncos supraaórticos.